Tomografía computada de tórax
Hallazgos: Examen técnicamente adecuado, con buena opacificación de la arteria pulmonar y sus ramas. No se observan defectos de llene en el árbol arterial pulmonar compatibles con trombos. Tronco de la arteria pulmonar de 34 mm de diámetro con una relación Ap/Ao mayor a 1 . Cámaras cardiacas de tamaño conservado, con relación VD/VI < 1. Grandes vasos mediastínicos sin alteraciones. Adenopatías mediastínicas traqueales bilaterales superiores e inferiores, subcarinales y paracardíacas derechas, la mayor de ellas subcarinal, de hasta 24 mm en su eje menor. Adenopatías cervicales anteriores y posteriores y axilares bilaterales. Leve derrame pleural bilateral. Pericardio sin alteraciones. Árbol traqueo-bronquial principal permeable. Pulmones sin imágenes de condensación ni nódulos sospechosos. atelectasias pasivas bibasales. Esqueleto torácico sin lesiones. Múltiples adenopatías abdominales principalmente retroperitoneales aumentadas de tamaño en estas últimas forman conglomerado compatible con proceso linfoproliferativo, descrito en estudio abdominal previo, sin cambios significativos.
Impresión: Examen sin evidencias de tromboembolismo pulmonar. Múltiples adenopatías bilaterales en los territorios descritos compatible con proceso linfoproliferativo. Leve derrame pleural bilateral asociado a atelectasias pasivas bibasales. Aumento de calibre del tronco arterial pulmonar, inespecífico.